Hallazgos: Se obtiene contraste adecuado de la arteria pulmonar y sus ramas. Defectos de llene compatibles con trombo en ramas segmentarias y subsegmentarias de todos los lóbulos pulmonares. Tronco de la arteria pulmonar de calibre normal. Cámaras cardiacas de tamaño normal. Relación VD/VI menor a 1. Tráquea y bronquios principales permeables. No se observa foco de condensación. No se observa derrame pleural.
Impresión: Tromboembolía pulmonar segmentaria bilateral, sin evidencias de sobrecarga ventricular derecha.